Hallazgos:
Examen técnicamente adecuado, con buena opacificación de la arteria pulmonar y sus ramas. Se observan defectos de llene centrales en la arterias segmentarias del lóbulo superior derecho, lóbulo medio e inferior derecho. A izquierda existen similares hallazgos en las arterias segmentarias del lóbulo superior (segmento anterior , apicoposterior y lingulares) e inferior (segmento superior y basales). Tronco de la arteria pulmonar de 28 mm de diámetro. Cámaras cardiacas de tamaño conservado, con relación VD/VI < 1. Pericardio sin alteraciones. Grandes vasos mediastínicos sin alteraciones. No se observan linfonodos mediastínicos aumentados de tamaño. No se aprecia derrame pleural . Árbol traqueo-bronquial principal permeable. Atelectasias bibasales subsegmentarias. No se aprecia imágenes de condensación ni nódulos mayores de 6 mm. Esqueleto torácico sin lesiones traumáticas ni destructivas evidentes.

Impresión:
Hallazgos compatibles con tromboembolismo pulmonar bilateral segmentario de aspecto reciente según lo descrito, sin signos de sobrecarga de cavidades derechas. Se avisa a medico tratante de hallazgo